Hallazgos:
Arbol tráqueo bronquial principal permeable. No se observa focos de condensación. Nódulos pulmonares de 3 mm en el segmento anterior del lóbulo superior derecho (imagen 52 y 62), no presentan cambios significativos respecto a examen anterior. No se observa derrame pleural ni neumotórax. Cámaras cardíacas de tamaño normal. Vasos mediastínicos de calibre normal. Cambios postquirúrgicos de gastrectomía total con anastomosis a nivel del esófago distal supra-diafragmático. No se identifican linfonodos mediastínicos aumentados de tamaño. Esqueleto sin alteraciones relevantes.

Impresión:
Examen sin cambios respecto a estudio previo.